INFORME DE TC DE TÓRAX

DESCRIPCIÓN DE HALLAZGOS:
Árbol traqueobronquial principal permeable. Pulmones adecuadamente insuflados, sin imágenes de condensación ni nódulos sospechosos. Mínimas bronquiectasias cilíndricas, mayor hacia los lóbulos inferiores con imputación mucosa en el lóbulo inferior derecho. Algunas bronquiolectasias y un foco de bronquiolitis en lóbulo inferior izquierdo. Superficies pleurales y pericardio sin alteraciones. Corazón de tamaño normal. Grandes vasos mediastínicos de trayecto y calibre normales. Linfonodos paratraqueales y subcarinales de hasta 7 mm. Linfonodo hiliar derecha de 8 mm. Linfonodos cervicales inferiores izquierdos de hasta 7 mm., no confluentes Esqueleto torácico sin lesiones traumáticas ni infiltrativas. Dilatación del esófago torácico, con contenido hidroaéreo.

IMPRESIÓN DIAGNÓSTICA:
Leve aumento de tamaño de linfonodos mediastínicos, inespecíficos. Mínimas bronquiectasias cilíndricas y bronquiolectasias en lóbulo inferior izquierdo. Dilatación del esófago torácico.